Informe de TC de tórax

Hallazgos:
Árbol traqueobronquial principal permeable, con algunas secreciones en tráquea. Se han resuelto las opacidades de relleno alveolar visibles en estudio previo. Persistiendo las imágenes de retículo con algunas bandas fibrosas de predominio en el aspecto posterior de los lóbulos inferiores, con alguna bronquiectasias por tracción, que puede corresponder a fibrosis residual. No se observa derrame pleural, ni pericárdico. Grandes vasos mediastínicos de calibre normal. Corazón de tamaño normal. No se identifican linfonodos mediastínicos aumentado de tamaño. Esqueleto torácico sin lesiones óseas de carácter agresivo.

Impresión diagnóstica:
Persistencia de imágenes pulmonares en contexto evolutivo de neumopatía COVID-19.